Tomografía computada de tórax

Hallazgos:
Vía aérea principal permeable, con tubo traqueal a 34 mm de la carina, bien posicionado. No se observa focos de condensación. Aparición de atelectasia casi completa de los segmentos posterior y apical del lóbulo superior derecho Aumento del derrame pleural bilateral, actualmente moderado, con densidad de agua, y con un pequeño lóculo lateroinferior aórtico izquierdo. Engrosamiento pleuroparenquimatoso apical bilateral, con una prolongación nodular a izquierda de 12 mm, sin cambios. Tronco de la arteria pulmonar mide 30 mm. Persisten defectos de llenado compatible con trombos en rama lingular, sin cambios. Trombosis de aspecto agudo-subagudo de vena yugular interna izquierda, con oclusión del 70% de su lumen y 50 mm longitud cefalocaudal; hacia distal se observa permeable y de menor calibre, compatible con oclusión crónica. Aorta y vasos supraaórticos permeables y de calibre normal, con ateromatosis. Corazón de tamaño normal. No se observa derrame pericárdico. No se observan linfonodos mayores 10 mm. Linfonodos mediastínicos e hiliares derechos calcificados, sin cambios. No se observan lesiones óseas de aspecto agresivo. Fractura por aplastamiento de plataforma superior de T12, sin variaciones. Nódulo mamario derecho calcificado, sin variaciones. Catéter central periférico izquierdo con extremo distal en vena cava superior, sin cambios. Sonda con extremo en el cuerpo gástrico.

Impresión diagnóstica:
Moderado derrame pleural bilateral, de mayor cuantía y con pequeño lóculo lateroaórtico izquierdo. Atelectasia parcial del lóbulo superior derecho. Trombosis aguda - subaguda yugular interna izquierda. Resto del examen sin cambios significativos.